Hallazgos:
Árbol traqueobronquial principal permeable. Difuso engrosamiento parietal bronquial de mayor magnitud a derecha y predominantemente central que se asocia a engrosamiento septal liso de distribución perihiliar bilateral. Atelectasias subsegmentarias bibasales. Opacidades nodulares en vidrio esmerilado de distribución preferentemente peribronquial de hasta 20 mm de diámetro, en mayor número y tamaño en el pulmón derecho. En la base hemitórax izquierdo se observa un aumento de atenuación en vidrio esmerilado y condensación irregular, que se relaciona con el área de anastomosis esófago enteral y que puede corresponder a cambios post actínicos. Leve derrame pleural bilateral. Superficies pleurales lisas. Corazón de tamaño normal. Leve cantidad líquido pericárdico. Grandes vasos del mediastino de calibre normal, permeables. Múltiples adenopatías paratraqueales bilaterales, subcarinales, subaórticas e hiliares bilaterales. Adenopatias axilares derechas de hasta 25 mm, con tendencia a confluir. Esqueleto torácico sin lesiones destructivas evidentes. Cambios postquirúrgicos de gastrectomía total con una pequeña hernia hiatal.

Impresión diagnóstica:
Adenopatías confluentes mediastínicas e hiliares bilaterales, altamente sospechosas de diseminación de su primario conocido. Engrosamiento bronquial y septal bilateral que corresponde a invasión o congestión linfática pulmonar. Adenopatías axilares derechas. La opacidades nodulares en vidrio esmerilado descritas pueden estar en contexto de un compromiso inflamatorio. Leve derrame pleural bilateral. Leve derrame pericárdico.